TC de tórax

Hallazgos:
Árbol traqueo bronquial principal permeable. No se observa imágenes de condensación. Banda parenquimatosa basal posterior derecha, de aspecto cicatricial. Nódulo pulmonar en el segmento superior del lóbulo inferior derecho de 5 mm. (imagen 84). Dos pequeños nódulos calcificado izquierdos de 2 mm, benignos. Corazón aumentado de tamaño, con relación VD/VI >a 1 mm. No se observa derrame pericárdico. Grandes vasos mediastínicos de calibre y trayecto conservado. Tronco de arteria pulmonar mide 28 mm. No se observa linfonodos mediastínicos aumentados de tamaño. Esófago dilatado, con contenido líquido, sin engrosamientos parietales evidentes. Esqueleto torácico dorsal sin lesiones traumáticas ni destructivas. Espondilosis dorsal.

Impresión diagnóstica:
Nódulo pulmonar en LID, de naturaleza indeterminada. Cardiomegalia.